TC DE TÓRAX
DESCRIPCIÓN DE HALLAZGOS: Vía aérea principal permeable. Engrosamiento difuso de las paredes bronquiales. Bronquiectasias cilíndricas en segmentos basales de ambos lóbulos inferiores, sin variación significativa. No se observan focos de condensación. Los nódulos pulmonares bilaterales ya conocidos no han variado significativamente . Los de mayor tamaño se ubican en el segmento basal lateral del lóbulo inferior derecho de 8 mm (imagen 220), en el segmento basal posterior del lóbulo inferior izquierdo de 7 mm (imagen 200) y en lóbulo el lóbulo medio de 6 mm (imagen 203). Enfisema paraseptal sustancial bilateral y leve centrolobulillar de predominio en lóbulos superiores. Persisten las finas densidades reticulares subpleurales bilaterales de predominio basal, asociado a la tenue opacidad en vidrio esmerilado, que no ha variado significativamente. Pericardio sin alteraciones. No se observa derrame pleural. Grandes vasos mediastínicos de calibre y trayecto normales. Placas ateroma mixtas aórticas y en vasos supraaórticos. Corazón de tamaño normal. Calcificaciones en vasos coronarios, con stent en arteria coronaria derecha. No se observan adenopatías mediastínicas. Esqueleto torácico sin lesiones agresivas. Cambios degenerativos en columna dorsal. Glándula tiroides aumentada de tamaño, con algunos nódulos hipodensos y calcificaciones en forma bilateral.
IMPRESIÓN: Enfisema sustancial paraseptal bilateral y leve centrolobulillar asociado densidades reticulares, posiblemente en contexto de una enfermedad intersticial difusa asociada al hábito tabáquico, que no ha progresado significativamente. Nódulos pulmonares bilaterales de naturaleza indeterminada, estables. Bronquiectasias cilíndricas basales. Ateromatosis aortocoronaria. Bocio multinodular.